TC de tórax
Hallazgos: Árbol traqueobronquial principal permeable. Bandas atelectásicas subsegmentarias basales izquierdas. Nódulos sólidos poligonales adyacentes a la cisura menor, con aspecto de linfonodos intrapulmonares (imágenes 139 y 145). No se identifican condensaciones. Trazas de enfisema centrolobulillar. Superficies pleurales y pericárdicas sin alteraciones. Corazón de tamaño normal. Relacion VD/VI menor a 1. Pericardio fino Grandes vasos mediastínicos de calibre y trayecto habitual. Imágenes hipodensas intraluminales compatibles con trombos en la arteria para el segmento apicoposterior del lóbulo superior izquierdo y en la bifurcación arterial pulmonar para los segmentos anterior y posterior del lóbulo superior derecho. No se identifican linfonodos mediastínicos mayores de 10 mm. Compromiso difuso del esqueleto torácico con múltiples lesiones osteolíticas y signos de fracturas en los cuerpos vertebrales T4 T10 y L2.
Impresión: Tromboembolia pulmonar bilateral de ramas segmentarias, sin evidencias de sobrecarga del VD. Compromiso difuso del esqueleto torácico compatible con diagnóstico de referencia.